HALLAZGOS:
Artefacto de movimiento respiratorio, lo cual limita la interpretación del examen. Árbol traqueo-bronquial principal permeable. Bandas parenquimatosas en ambas bases, de aspecto atelectásico. No se observa imágenes de condensación ni nódulos sospechosos. Superficies pleurales y pericardio sin alteraciones. Corazón de tamaño normal. Grandes vasos mediastínicos de calibre conservado. Tronco de arteria pulmonar de 29 mm de diámetro. Catéter venoso de inserción periférica derecho con extremo distal en vena cava superior. Pequeña adenopatía prevascular izquierda de 12 mm, no se observa otros linfonodos mediastínicos aumentados de tamaño. Esqueleto torácico sin lesiones. Engrosamiento de la pared del esófago distal y várices periesofágicas.

IMPRESIÓN:
Atelectasias bibasales. Várices periesofágicas. Pequeña adenopatía prevascular izquierda.